Informe de TC de tórax

Hallazgos:
Tubo traqueal bien posicionado. Tráquea y bronquios principales permeables. Valoración del parénquima pulmonar limitada por artefacto de movimiento respiratorio, en esta condiciones se extensos focos de consolidación parenquimatosos comprometen ambos lóbulos inferiores, sin observar áreas de cavitación en su espesor. Leve derrame pleural bi basal, sin evidencia de realce de las hojas pleurales. Restantes segmentos ventilados del parénquima pulmonar presentan algunos focos en vidrio esmerilado, probablemente residuales. Silueta cardíaca aumentada de tamaño, calcificaciones del arco aórtico y coronarias. Pericardio levemente engrosado. Sonda enteral por esófago torácico con extremo distal en abdomen. Vía venosa izquierda con extremo distal en vena cava superior. No se demostró neumotórax.

Impresión:
Extensa consolidación de ambos lóbulos inferiores, leve derrame pleural asociado. Ateromatosis aortocoronaria.